Tomografía computada de tórax
Antecedentes: Secuelas de TBC. Hipertensión pulmonar. Obs tromboembolismo pulmonar crónico.
Descripción de hallazgos: Atelectasia cicatricial en el lóbulo superior derecho que compromete el segmento posterior asociado a bronquiectasias quísticas y varicosas. Banda parenquimatosa basales izquierdas, atelectásica o cicatricial. Patrón de atenuación en mosaico bilateral con zonas de menor densidad que también presentan menor vascularización. Leves bronquiectasias cilíndricas basales. No se observa derrame pleural. Aorta torácica de calibre conservado. Placas de ateroma distribuidas principalmente en el cayado. Aumento de calibre del tronco de la arteria pulmonar, mide 40 mm. Aumento de calibre de arterias segmentarias, algunas con un trayecto tortuoso. No se observan defectos de llene en el territorio vascular pulmonar sugerentes tromboembolismo. No hay evidencias de shunt derecha-izquierda. Corazón de tamaño normal. Gruesas calcificaciones en el anillo la válvula mitral. No se observan linfonodos mediastínicos o hiliares aumentados de tamaño. Linfonodos calcificados en el hilio izquierdo. Leves cambios degenerativos de columna dorsal. Hernia de Bochdalek izquierda con contenido adiposo.
Impresión diagnóstica: Hallazgos compatibles con hipertensión pulmonar. No se observan signos sugerentes tromboembolismo. Atelectasia cicatricial en el lóbulo superior derecho. Bronquiectasias, mayores en este segmento. Signos de bronquiolitis constrictiva. Aterosclerosis aórtica.